TC DE TÓRAX
HALLAZGOS: Traquea y bronquios permeables, de calibre normal. No se observan focos de condensación ni nódulos sospechosos. Superficies pleurales normales, sin derrame. Aorta torácica y arteria pulmonar de calibre conservado. Vía venosa en aurícula derecha. Corazón de tamaño normal. Linfonodos hiliares y mediastínicos de tamaño normal. No se identifican lesiones óseas.
IMPRESIÓN: Examen sin hallazgos sugerentes de diseminación en el tórax.